DESCRIPCIÓN DE HALLAZGOS: Vía aérea principal permeable. Múltiples nódulos y masas pulmonares bilaterales de densidad homogénea distribuidas en todos los lóbulos. Apareciendo nuevas lesiones en sitios drenados. Atelectasias bibasales. Derrame pleural bilateral de significativa menor cuantía en hemitórax derecho y leve menor cuantía a izquierda. Se observan tubos de drenaje tipo pigtail bien posicionados en bases pulmonares. Corazón de tamaño normal. Pericardio sin alteraciones. Ateromatosis coronaria. Grandes vasos hiliares y mediastínicos de trayecto y calibre conservado. Placas de ateroma calcificadas en vasos supra-aórticos, arco aórtico y aorta descendente. Catéter venoso subclavio derecho con extremo distal en aurícula derecha Múltiples linfonodos mediastínicos aumentados de tamaño, sin cambios respecto a examen previo. Lesiones degenerativas en cuerpos vertebrales.
IMPRESIÓN: Múltiples masas y nódulos pulmonares compatibles con diseminación secundaria de primario conocido. Adenopatías mediastínicas de aspecto metastásico. Derrame pleural bilateral de menor cuantía, tubos de drenaje bien posicionados.